HALLAZGOS: Examen técnicamente adecuado, con buena opacificación de la arteria pulmonar y sus ramas. No se observan defectos de llene en el árbol arterial pulmonar central, lobar ni segmentario compatibles con trombos. Tronco de la arteria pulmonar de 27 mm de diámetro. Corazón aumentado de tamaño expensas de cámaras izquierdas, con relación VD/VI < 1. Resto de grandes vasos mediastínicos sin alteraciones. Ateromatosis aorto-coronaria, sin cambios. Se ha retirado catéter yugular derecho. Adenopatías paratraqueales, subcarinales y en ambos hilios, estables en tamaño. Leve derrame pleural bilateral, mayor a derecha, de mayor magnitud que en examen previo. No se observa derrame pericárdico. Árbol traqueo-bronquial principal permeable. Persisten los focos de relleno alveolar multifocales, de similar cuantía y magnitud, marginado por leve menor cantidad de vidrio esmerilado. No se identifican lesiones cavitadas. Engrosamiento septal y del intersticio axial, asociado a vidrio esmerilado difuso. Mínimo enfisema paraseptal. Cambios degenerativos en columna dorsal, con gruesos osteofitos. Sonda enteral con extremo distal en cavidad gástrica.
IMPRESIÓN DIAGNÓSTICA: Examen sin evidencias de tromboembolismo pulmonar. Signos de edema pulmonar. Leve derrame pleural bilateral, de mayor cuantía que en examen previo. Compromiso pulmonar multifocal, sin cambios significativos. Mínimo enfisema pulmonar.